Informe de TC de tórax
Hallazgos: Tronco de la arteria pulmonar permeable, de calibre normal (19 mm), con adecuado contraste alcanzando 430 UH. Se observan defectos de llene hipodensos centrales de aspecto agudo en las ramas para los segmentos ápicoposterior y anterior del lóbulo superior izquierdo, basal lateral del lóbulo inferior izquierdo, posterior y anterior del lóbulo superior derecho y en la rama para el lóbulo inferior derecho. Aorta de calibre normal, permeable, con pequeñas placas de ateroma en arco. Corazón de tamaño normal, relación VD/VI menor de 1. No se observan adenopatías mediastínicas. Traquea y bronquios principales permeables. Atelectasia de los segmentos basales del lóbulo inferior derecho y subsegmentarias basales izquierdas, asociado a derrame pleural bilateral, leve a izquierda y moderado a derecha. En cortes abdominales se observa hidroneumoperitoneo.
Impresión: Tromboembolismo pulmonar segmentario bilateral, de segmentos ápicoposterior y anterior del LSI, basal lateral del LII, posterior y anterior del LSD y rama para segmentos basales del LID. Atelectasias bibasales asociado a derrame pleural moderado a derecha y leve a izquierda. Ateromatosis aortica.